DESCRIPCIÓN DE HALLAZGOS:
Fracturas desplazadas del 1°, 3°, 4° y 5° arcos costales por su aspecto lateral. Fracturas no desplazadas del extremo póstero-medial y lateral del 2° arco costal y arcos posteriores de las 3°, 4°, 5°, 6°, 7°, 8° y 11° arcos costales posteriores. Fractura conminuta no desplazada de apófisis coracoides izquierda. Árbol traqueo-bronquial principal permeable. Foco de condensación que compromete todos los segmentos del lóbulo inferior izquierdo asociado a una imagen quística en el interior compatible con una laceración. Otra laceración de observa en la región periférica del segmento ápico-posterior del LSI adyacente a la fractura del 4º y 5º arco costal. Pequeño foco en vidrio esmerilado en el segmento anterior del lóbulo superior izquierdo. Bandas atelectásicas en los segmentos basales del LID y en el LSD. Pequeño neumotórax izquierdo. No se observa derrame pleural. Grandes vasos mediastínicos de trayecto y calibre normales. No se observa derrame pericárdico ni neumomediastino. Corazón de tamaño normal. No se observan linfonodos mediastínicos aumentados de tamaño. Extenso enfisema de partes blandas de la pared torácica izquierda. IMPRESIÓN TOMOGRAFICA: M

IMPRESIÓN:
Fractura no desplazada de la apófisis coracoides. Extenso foco de condensación del lóbulo inferior izquierdo compatible con una contusión pulmonar. Dos laceraciones pulmonares izquierdas. Pequeño neumotórax izquierdo. Enfisema de partes blandas pared torácica izquierda.